Tomografía computada de tórax

Descripción de hallazgos:
Árbol traqueo bronquial principal permeable. Tubo traqueal bien posicionado. Pulmones hipoinsuflados. Tubo pleural que ingresa por pared torácica derecha y extremo distal en la cavidad pleural posterior, a nivel de la carina, con resolución casi completa del neumotórax conocido, Persiste la atelectasia del lóbulo superior con signos de obstrucción bronquial. Atelectasias basales bilaterales. Leve derrame pleural bilateral. Corazón y grandes vasos sin cambios. Resolución casi completa del neumomediastino superior y reducción casi completa del enfisema subcutáneo supra e infraclavicular. Se ha retirado la vía venosa subclavia izquierda. Se mantiene vía venosa yugular izquierda, con extremo distal en la vena innominada. No se identifican linfonodos mediastínicos aumentados de tamaño. Sonda enteral con extremo distal en la cavidad gástrica.

Impresión:
Resolución casi completa del neumotórax ipsilateral. Atelectasia lobar superior derecha obstructiva. Atelectasias basales bilaterales. Resolución casi completa del neumomediastino. Disminución significativa del enfisema subcutáneo supra e infraclavicular.